TC de tórax

Hallazgos:
Vía aérea central permeable, con secreciones en tráquea distal. Engrosamiento bronquial. Tráquea en su tercio medio desviada a derecha, por presencia de masa de partes blandas en mediastino superior, de bordes bien definidos y algo lobulados, que muestra similar realce y una pequeña área de continuidad con la glándula tiroides. En su espesor presenta una pequeña imagen hipodensa de 5 mm y una posible calcificación puntiforme. No se dispuso de estudio no contrastado para evaluar hiperdensidad espontánea. Artefacto de movimiento e hipoinsuflación, que limita la evaluación parenquimatosa, en este contexto no identifico focos de condensación. Opacidad nodular basal posterior derecha de 6 mm. Pocos bandas parenquimatosas bilaterales, algunas retráctiles en lóbulos superiores. Corazón de tamaño normal. Calcificaciones en vasos coronarios y del plano valvular aórtico. No se observa derrame pleural ni pericárdico. Calcificaciones pleurales apicales derechas y en relación al hemidiafragma derecho. No identifico placas pleurales a izquierda. Aorta torácica de calibre normal, con placas calcificadas en el arco y segmento descendente. Troncos vasculares supraaórticos elongados y con calcificaciones parietales. Tronco de la arteria pulmonar de calibre normal. No se identifican linfonodos mediastínicos aumentados de tamaño. Esqueleto torácico sin lesiones agresivas evidentes. Cambios degenerativos en columna. Pequeña hernia hiatal por deslizamiento. En cortes visibles del abdomen se aprecia adelgazamiento del parénquima renal y posible hidronefrosis bilateral, divertículos colónicos.

Impresión:
Masa en mediastino superior, que impresiona corresponder a extensión de tejido tiroideo intratorácico. Nódulo pulmonar basal derecho, indeterminado. Placas calcificadas pleurales derechas inespecíficas. Ateromatosis aortocoronaria y de vasos supraaórticos. Pequeña hernia hiatal.